Descripción de hallazgos: Se logra adecuado contraste a nivel de la arteria pulmonar y ramas segmentarias. No se observan defectos de llene sugerentes de trombos. Arteria pulmonar de calibre normal. Grandes vasos mediastínicos de trayecto y calibre normal. Cámaras cardiacas de tamaño normal, sin desviación de septo y con relación VD/VI menor a 1. Pulmón izquierdo de menor volumen. Bronquiectasias cilíndricas en el lóbulo superior izquierdo, asociadas a bandas parenquimatosas de aspecto cicatricial. En el espesor de este hallazgo se identifica una masa con centro hipodenso que no capta contraste, que mide hasta 40 mm. Bronquiectasias cilíndricas en el lóbulo inferior izquierdo. Múltiples nódulos centrolobulillares bilaterales, mayores a izquierda, muchos de los cuales presentan configuración en árbol en brote. No se observa derrame pleural. No se observa linfonodos mediastínicos aumentados de tamaño. Corazón de tamaño normal.
Impresión diagnóstica: Examen sin evidencias de TEP. Extenso compromiso del parénquima pulmonar bilateral con innumerables imágenes nodulares centrolobulillares, algunas con disposición de árbol en brote. Puede corresponder, como primera posibilidad, a una extensa bronquiolitis infecciosa bilateral, asociada a bronquiectasias, y en este contexto se debe considerar una TBC dentro del diagnóstico diferencial. Masa de aspecto necrótico en el LSI, de origen posiblemente inflamatorio, que puede corresponder a un absceso o puede estar en contexto de TBC. Correlacionar con antecedentes y controlar para descartar origen no infeccioso. Cambios cicatriciales en el pulmón izquierdo.